TC DE TÓRAX
HALLAZGOS: Árbol traqueo-bronquial principal permeable. Algunas bronquiectasias aisladas en los lóbulos inferiores. Pulmones sin imágenes de condensación ni nódulos mayores a 4 mm. Atelectasias subsegmentarias en lóbulos inferiores. Superficies pleurales sin alteraciones. Corazón levemente aumentado de tamaño. Pericardio sin derrame. Extensas calcificaciones del plano valvular aórtico y en arterias coronarias. Grandes vasos mediastínicos de trayecto y calibre normales. Placas de ateroma calcificadas marginales en arco aórtico distal, aorta descendente proximal y tronco arterial braquiocefálico. No se observa linfonodos mediastínicos aumentados de tamaño. Esqueleto torácico sin lesiones traumáticas ni infiltrativas evidentes.
IMPRESIÓN: Signos de valvulopatía aórtica. Ateromatosis aorto-coronaria.